TC de tórax
Hallazgos: Se logra adecuado contraste a nivel de arteria pulmonar y ramas segmentarias. No se observan defectos de llene sugerentes de trombos. Arteria pulmonar a nivel de la bifurcación de calibre normal. Cámaras cardiacas de tamaño normal, sin desviación de septo y con relación VD/VI menor a 1. Grandes vasos mediastínicos de trayecto y calibre normales. Árbol tráqueo-bronquial principal permeable. Engrosamiento de las paredes bronquiales. Pulmones sin imágenes de condensación ni nódulos mayores de 4 mm. Atelectasias subsegmentarias en el lóbulo inferior izquierdo. Enfisema paraseptal y centrolobulillar en campos pulmonares superiores. No se observa derrame pleural. No se observa linfonodos mediastínicos aumentados de tamaño. Dos linfonodos en el hilio derecho aumentados de tamaño, miden 8 mm y 7 mm en el eje menor.
Impresión: Examen negativo para tromboembolismo pulmonar. Enfisema pulmonar. Engrosamiento bronquial, hallazgo inespecífico. Bandas atelectásicas en la base pulmonar izquierda. Linfonodos hiliares derechos aumentados de tamaño.